Informe de TC de tórax

Hallazgos:
Árbol traqueo-bronquial principal permeable. No se observan imágenes de condensación. No han aparecido nódulos pulmonares sospechosos. Superficies pleurales y pericardio sin alteraciones. Corazón de tamaño normal. Grandes vasos mediastínicos de trayecto y calibre normales. No se observan linfonodos mediastínicos aumentados de tamaño. Esqueleto torácico sin lesiones infiltrativas evidentes. Foco de enostosis en manubrio esternal, sin cambios. Hernia hiatal por deslizamiento.

Impresión:
Examen sin signos de diseminación torácica. Hernia hiatal.